Hallazgos: Extenso derrame pleural derecho, asociado a atelectasia pasiva de segmentos apical y posterior del LSD, del lóbulo medio y LID ipsilateral. Hay realce difuso de la pleura, lineal pero con áreas nodulares hacia el seno costofrénico, donde alcanza un espesor de 7 a 8 mm. Pulmón izquierdo bien insuflado, sin imágenes de condensación ni nódulos. Mediastino moderadamente desplazado a izquierda. Grandes vasos mediastínicos de calibre normal. Calcificaciones parietales aorticas y de arteria subclavia izquierda. Arteria pulmonar permeable. Linfonodos mediastinicos menores de 10 mm, algunos con calcificaciones centrales puntiformes. Corazón de tamaño normal. En cortes abdominales se ve quistes renales.
Impresión: Extenso derrame pleural derecho, asociado a realce nodular de la pleura.